Descripción de hallazgos: Árbol traqueo-bronquial principal permeable. Pulmones adecuadamente insuflados, sin imágenes de condensación. Se observan cuatro nódulos de menos de 4 mm, inespecíficos (imagen 110, 166, 193, 205) Superficies pleurales y pericardio sin alteraciones. Corazón de tamaño normal. Ateromatosis cálcica aortica y de vasos supraaórticos. Aorta ascendente mide 40 mm de diámetro. Pequeña calcificación en el territorio coronaria izquierdo. No se observan linfonodos mediastínicos aumentados de tamaño. Esqueleto torácico sin lesiones traumáticas ni infiltrativas evidentes. Espondilosis dorsal.
Impresión: Pequeños nódulos pulmonares inespecíficos. Ateromatosis aortica y de vasos supraaórticos.